TOMOGRAFÍA COMPUTADA DE TÓRAX

HALLAZGOS:
Aorta torácica de calibre y trayecto conservados en todos sus segmentos. No se observa flap de disección, ulcera penetrante ni hematoma intramural. Escasas placas ateromatosas calcificadas a nivel del arco aórtico. Tronco de la arteria pulmonar de 25 mm de diámetro. No se observan defectos de llene en sus ramas. Corazón de tamaño normal. Linfonodos mediastínicos de tamaño normal. Superficies pleurales y pericardio sin alteraciones. Árbol traqueo-bronquial principal permeable. Pulmones adecuadamente insuflados, sin imágenes de condensación ni nódulos. Leve a moderado enfisema paraseptal en los lóbulos superiores. Esqueleto torácico sin lesiones.

IMPRESIÓN:
Ateromatosis cálcica a nivel del arco aórtico. Enfisema paraseptal en los lóbulos superiores